Hallazgos: Tráquea y bronquios principales permeables, con algunas secreciones en el lumen de la tráquea. Engrosamiento de las paredes bronquiales bilateral. Pequeño foco de relleno alveolar en la periferia del segmento medial del lóbulo medio. Tenues opacidades parenquimatosas en vidrio esmerilado difusas bilaterales, de predominio central. Se observa aumento de grosor de los septos interlobulillares y del intersticio axial. Banda parenquimatosa densa en el lóbulo superior derecho de aspecto cicatricial. Algunos nódulos pulmonares bilaterales menores de 4 mm. No se observa derrame pleural ni neumotórax. Aorta torácica de calibre conservado, con placas de ateroma parietales calcificadas y en troncos supraaórticos. El tronco de la arteria pulmonar mide 34 mm. Corazón de tamaño normal. Calcificaciones en arterias coronarias y en plano valvular mitral. Linfonodos mediastínicos de tamaño conservado. Pequeño nódulo hipodenso tiroideo izquierdo de 5 mm. Clips quirúrgicos perigástricos y en retroperitoneo. Lesiones focales renales izquierdas, una de ellas espontáneamente hiperdensa de 4 mm. Imagen hipodensa nodular suprarrenal izquierda de 19 mm.
Impresión diagnóstica: Opacidades pulmonares en vidrio esmerilado bilaterales, inespecíficas, que pudieran ser de origen inflamatorio - infeccioso. El aumento de grosor del intersticio puede ser parte del compromiso inflamatorio o traducir un componente congestivo asociado. Pequeño foco de relleno alveolar en lóbulo medio. Aumento de calibre del tronco de la arteria pulmonar. Ateromatosis cálcica aórtica, de troncos supraaórticos y de arterias coronarias. Pequeño nódulo tiroideo izquierdo. Nódulo suprarrenal y lesiones focales renales a izquierda de naturaleza indeterminada.